Tomografía computada de tórax

Antecedentes Obs Neumonia por Covid. Halazgos: Artefacto de movimiento. Vía aérea central principal permeable. Opacidades en vidrio esmerilado y focos de condensación bilaterales en todos los lóbulos pulmonares, de distribución predominante periférica. Los focos de condensación se observan mayormente hacia el aspecto posterior y basal de ambos campos pulmonares. Se asocia engrosamiento llso septal de similar distribución. No se observan nódulos sospechosos. Nódulo calcificado en lóbulo superior derecho de 3 mm, benigno. Superficies pleurales y pericardio sin alteraciones. Corazón de tamaño normal. Extensas calcificaciones en arterias coronarias. Grandes vasos mediastínicos de trayecto y calibre conservados. Ateromatosis cálcica aórtica y de vasos supraaórticos. Linfonodos mediastínicos menores de 10mm. Linfonodo para-aórtico derecho calcificado. No se observan lesiones óseas destructivas en el esqueleto torácico. Calcificaciones puntiformes en grupos pielocaliciales bilaterales.

Impresión:
Hallazgos altamente sugerentes de neumonía multifocal Covid 19. Ateromatosis aórtica, de vasos supraaórticos y coronaria. Nefrolitiasis bilateral.